Informe de TC de tórax

Descripción de hallazgos:
Tráquea y bronquios principales permeables. Pulmones poco insuflados, presentan compromiso difuso, caracterizado por aumento de la densidad en vidrio esmerilado, que se distribuye de preferencia en la región periférica de ambos campos, asociado a atelectasias subsegmentarias de lóbulos inferior y la língula. Aorta y arteria pulmonar de calibre normales, no hay adenopatías mediastínicas. Vía venosa yugular derecha con extremo de catéter en vena cava superior. Aorta toráica de calibre normal. Finas calcificaciones aórticas y coronarias. Sonda enteral por esófago torácico con estremo distal dirigido hacia el abdomen. No hay derrame pleural ni pericárdico. En ventana ósea se advierte múltiples imágenes de fractura con acuñamiento de cuerpos vertebrales dorsasles bajos.

Impresión diagnóstica:
Alteración pulmonar difusa con vidrio esmerilado, como hallazgo predominante, en el contexto clínico del paciente. Infección por germen oportunista v/s reacción a drogas como principales diagnósticos diferenciales. Múltiples fracturas flexocompresivas dorsales bajas.